Tomografía computada de tórax

Hallazgos:
Tráquea y bronquios centrales permeables. Enfisema pulmonar de carácter leve, distribución paraseptal y predomino en lóbulos superiores. Respecto al estudio previo (4 de febrero del 2013), persisten nódulos pulmonares bilaterales, de ubicación subpleural, de mayor tamaño mide 5 mm y se encuentra adyacente a la cisura mayor derecha en el segmento basal anterior del lóbulo inferior y no ha variado significativamente. No hay nuevos nódulos pulmonares. Aorta torácica de calibre normal, con calcificación del arco. Arteria pulmonar de calibre normal. Corazón de tamaño conservado. No hay derrame pleural ni derrame pericárdico.

Impresión:
Control de nódulos pulmonares, estables, leve enfisema. Ateromatosis aórtica.